Hallazgos:
Vía aérea permeable, con imagen ovalada en traquea, a 7 cm de la carina, compatible con secreciones. Nódulos calcificados de 9 mm y 3 mm en el lóbulo medio y de 3 mm en el lóbulo inferior izquierdo(71/81) Derrame pleural derecho de leve a moderada cuantía, se le ha agregado leve neumotórax derecho. Foco atelectasia en lóbulo inferior derecho. Pequeñas áreas de enfisema centrolobulillar en el segmento superior del LID. Superficie pericardio sin alteraciones. Corazón de tamaño normal. Grandes vasos mediastínicos de trayecto y calibre normales. Ateromatosis calcificada aortica y coronaria. Aumento de tamaño de linfonodo paratraqueal derecho y subcarinal de 10 mm, este ultimo con una calcificación periférica. Esqueleto torácico sin lesiones traumáticas ni infiltrativas evidentes. Tubo de drenaje pleural derecho, su extremo se encuentra fuera de la cavidad pleural, en el plano subescapular del vértice inferior de la escápula, además existe enfisema en planos grasos regionales.

Impresión:
Neumotórax derecho de leve cuantía Derrame pleural derecho de leve a moderada cuantía asociado atelectasia pasiva en el lóbulo inferior derecho Tubo de drenaje pleural derecho en posición anómala. Ateromatosis calcificada aortica y coronaria. Nódulos calcificados del lóbulo medio y en el segmento basal posterior izquierdo